Tomografía computada de tórax

Hallazgos:
Tráquea y bronquios principales de calibre conservado y permeables. Aorta, tronco de la arteria pulmonar y vasos supraaórticos de calibre conservado y permeables. Cavidades cardiacas sin alteraciones. No se observan linfonodos mediastínicos aumentados de tamaño. Esófago intratorácico sin alteraciones. Parénquima pulmonar de adecuada densidad. Numerosos nódulos bilaterales de diferentes tamaños, los mayores de 6 mm en segmento anterior del lóbulo superior derecho y Cuatro nódulos en el lóbulo medio, el mayor de ellos de 9 mm en el segmento medial. No se observan focos de condensación ni derrame pleural. No se observa neumotórax.

Impresión:
Nódulos pulmonares en el contexto clínico de la paciente impresionan implantes secundarios.